Informe de TC de tórax

Hallazgos:
Examen técnicamente adecuado, con buena opacificación de la arteria pulmonar y sus ramas. No se observan defectos de llene en el árbol arterial pulmonar compatibles con trombos agudos ni crónicos. Aumento de calibre del tronco de la arteria pulmonar y sus ramas, mide de 34 mm de diámetro. Cámaras cardiacas aumentadas de tamaño, a expensas de cámaras derechas, con relación VD/VI de 1,3. Resto de los grandes vasos mediastínicos de calibre y trayecto normal. Ateromatosis parcialmente calcificada de aorta y troncos supraórticos, destacando algunas placas hipodensas de superficie irregular en el arco aórtico. No se observan linfonodos mediastínicos aumentados de tamaño. Superficies pleurales y pericardio sin alteraciones. Árbol traqueo-bronquial principal permeable. Patrón de atenuación en mosaico pulmonar bilateral. Compromiso intersticial difuso con opacidades reticulares de predominio periférico y en ambas bases, asociado a bronquiolectasias por tracción y vidrio esmerilado. No se observa panal. Opacidades nodulares de 11 mm en el segmento lateral de LM (imagen 129) y 8 mm en el segmento basal lateral del LII (imagen 223). Esqueleto torácico sin lesiones traumáticas ni infiltrativas evidentes. Incidentalmente se observa un nódulo esplénico calcificado, posiblemente granuloma .

Impresión:
Enfermedad pulmonar difusa, con elementos de fibrosis, con patrón de posible UIP. Signos de hipertensión pulmonar. Cardiomegalia, a expensas de cavidades derechas. Opacidades nodulares pulmonares bilaterales de naturaleza indeterminada. Ateromatosis aortica y supraaortica.